Tomografía computada de tórax
Hallazgos: Árbol traqueo-bronquial principal permeable. No se observa imágenes de condensación. Nódulo de 2 mm en segmento anterior del lóbulo superior derecho (imagen 141), sin cambios. No se identifica nódulos sospechosos. Bandas atelectásicas del lóbulo inferior izquierdo, sin cambios. Superficies pleurales y pericardio sin alteraciones. Corazón de tamaño normal. Grandes vasos mediastínicos de calibre y trayecto normales. Linfonodo paraesofágico izquierdo de 10 mm, y linfonodos paracardíacos derechos de hasta 6 mm, sin cambios con respecto a estudio previo. Reservorio de quimioterapia en región pectoral izquierda, con catéter con extremo distal en vena subclavia izquierda. estenosis de la vena subclavia izquierda en relación al extremo distal del catéter. Esqueleto torácico sin lesiones traumáticas ni destructivas.
Impresión diagnóstica: Control de cáncer de colon, sin cambios significativos respecto al último control de 05/04/2017